TC de tórax
Descripción de hallazgos: Tráquea y bronquios permeables, de calibre conservado. Secreciones bronquiales. Enfisema pulmonar centro lobulillar en los lóbulos mayores superiores. No se observan focos de condensación. Nódulo de 12 mm. en el lóbulo inferior izquierdo, central, de contornos bien delimitados. Su densidad se encuentra en rango sólido. No se observa derrame pleural. Grandes vasos mediastínicos de trayecto y calibre conservado. Placas de ateroma en la pared aórtica y troncos supraaórticos y de arterias coronarias. Corazón de tamaño normal. Pericardio sin alteraciones. Linfonodos hiliares y mediastínicos de tamaño normal. No se observan lesiones óseas destructivas. Pequeño nódulo tiroídeo izquierdo hipodenso de 6 mm.
Impresión: Nódulo pulmonar en el lóbulo inferior izquierdo de naturaleza indeterminada. Enfisema pulmonar.